Hallazgos:
Examen técnicamente adecuado, con buena opacificación de la arteria pulmonar y sus ramas. Artefactos de movimiento que limitan la interpretación del examen. Pérdida de definición de la arteria para el segmento basal lateral del lóbulo inferior izquierdo, que impresionan corresponder a artefactos de movimiento. Corazón de tamaño aumentado, con relación VD/VI menor de 1. No se observa derrame pericárdico. Prótesis mitral. Extensas calcificaciones coronarias y signos de revascularización miocárdica. Dilatación del tronco arteria pulmonar, alcanza 37 mm, sin cambios. Aorta torácica de calibre conservado, con extensa ateromatosis mixta. Calcificaciones en los troncos supraaórticos. Persisten los linfonodos cervicales inferiores izquierdos y mediastínicos aumentados de tamaño, sin cambios. Derrame pleural derecho con lóculos y engrosamiento de las superficies pleurales sin cambios significativos. Se ha retirado el tubo de drenaje pleural derecho y se observa gas en los lóculos. Tubo traqueal bien posicionado Persisten los focos de condensación del lóbulo superior derecho sin variación significativa, con similar extensión. Imágenes parenquimatosas hiperdensas periféricas en relación a los focos de condensación, sin cambios. Atelectasia del lóbulo medio y lóbulo inferior sin variación. Alambres de esternotomía continuos. Catéter yugular derecho con extremo distal en vena cava superior. Sonda enteral avanzada al abdomen.

Impresión:
Angio TC de tórax con limitaciones técnicas por movimientos respiratorios, sin evidencia categórica de tromboembolismo. La pérdida de definición de la rama arterial basal lateral del lóbulo inferior izquierdo impresiona en ese contexto, y es menos probable que corresponda a un trombo. Derrame pleural derecho loculado, sin cambios. Foco de condensación del lóbulo superior derecho, sin cambios significativos. Atelectasia de lóbulo medio y condensación - ateñectasia del lóbulo inferior derecho. Resto del estudio sin nuevos hallazgos para consignar.